HALLAZGOS: Vía aérea central permeable. No se identifican focos de condensación ni nódulos pulmonares sospechosos. Pequeños nódulos pulmonares calcificados derechos de hasta 2 mm, benignos. Discreto retículo subpleural bilateral que persiste en adquisición en prono y es algo mayor en bases, donde asocia tenue vidrio esmerilado. Pequeñas bronquiolectasias por tracción en segmento basal posterior derecho. No se observa panal. Grandes vasos mediastínicos de calibre y trayecto conservados. Tronco de la arteria pulmonar mide 25 mm. Finas placas ateromatosas calcificadas en arco aórtico. Superficies pleurales y pericardio sin alteraciones. Corazón de tamaño normal. No se identifican linfonodos mediastínicos aumentados de tamaño. Esqueleto torácico sin lesiones agresivas evidentes. Cambios degenerativos en columna dorsal. Disminución difusa de la densidad hepática.
IMPRESIÓN: Signos sugerentes de enfermedad pulmonar intersticial difusa incipiente. Ateromatosis aórtica. Esteatosis hepática.